Antecedentes clínicos:
Accidente vascular cerebral.

Hallazgos:
Tráquea y bronquios permeables. No se observan focos de condensación. Opacidades atelectásicas posteriores bilaterales. Leve enfisema pulmonar. No se observan nódulos pulmonares sospechosos. Superficies pleurales sin engrosamientos o derrame. Arteria pulmonar de calibre conservado. Corazón de tamaño normal. Aorta ascendente de diámetro límite superior, mide 40 mm. No se observan adenopatías mediastínicas o hiliares. Linfonodo paratraqueal superior prominente de 8 mm. Linfonodos cervicales inferiores y axilares normales. Estructura ósea sin lesiones destructivas o infiltrativas. Fractura de la décima costilla izquierda antigua, con signos de no unión.

Impresión diagnóstica:
Leve enfisema pulmonar.